TC de tórax
Descripción de hallazgos: Árbol traqueo-bronquial principal permeable. No se observa focos de condensación ni nódulos sospechosos. Nódulo calcificado de 5 mm en el lóbulo inferior izquierdo, benigno. Leve enfisema paraseptal de predominio lóbulos superiores. Superficies pleurales y pericardio sin alteraciones. Corazón de tamaño normal. Grandes vasos mediastínicos de trayecto y calibre normal. No se observa linfonodos mediastínicos aumentados de tamaño. Esqueleto torácico sin lesiones traumáticas ni destructivas. Quiste renal derecho de aspecto simple de 22 mm.
Impresión: Leve enfisema pulmonar. Quiste simple renal derecho.